Informe de TC de tórax
Descripción de hallazgos: Examen limitado en visualización por artefacto de movimiento. Árbol traquebronquial principal permeable. Opacidades reticulares intralobulillares, subpleurales, de predominio periférico, sin claro gradiente ápico basal. Bronquiolectasias por tracción y tenue patrón en mosaico más evidente en regiones inferiores y medias. No se observa condensación ni nódulos sospechosos. Pequeña imagen quística del lóbulo inferior izquierdo. Superficie pleural y pericardio sin alteraciones. Corazón de tamaño normal. Grandes vasos mediastínicos de trayecto y calibre normales. Placas de ateroma calcificados aórtico y coronaria derecha. No se observan linfonodos mediastínicos aumentados de tamaño. Cambios degenerativos en columna dorsal. No se observan lesiones traumáticas ni infiltrativas en el esqueleto torácico.
Impresión diagnóstica: Enfermedad pulmonar difusa con elementos de fibrosis. Enfisema pulmonar. Ateromatosis aórtica y coronaria derecha.